Informe de TC de tórax
Descripción de hallazgos: Árbol tráqueo-bronquial principal permeable. En el parénquima pulmonar se advierte un nódulo de 8,8 mm en el segmento anterior del lóbulo superior derecho y un nódulo de unos 2 mm en el segmento medial del lóbulo medio. No observo otros nódulos pulmonares. Bronquiectasias cilíndricas e imágenes de impactación mucosa en el segmento posterior del lóbulo superior derecho. No observo adenopatías mediastínicas. La aorta y la arteria pulmonar son de calibre normal. Hay calcificaciones extensas en las arterias coronarias y el plano de la válvula aórtica. No observo derrame ni otras alteraciones pericárdicas. Vía venosa por reservorio de quimioterapia en pared torácica superior izquierda con extremo distal de catéter a nivel de la vena cava superior.
Impresión: Nódulos pulmonares a derecha. impactación mucosa del lóbulo superior derecho que pudieran corresponder a alteración de la vía aérea, o bien, ser de origen infeccioso. Ateromatosis calcificada de las arterias coronarias, esclerosis de la válvula aórtica.